Tomografía computada de tórax
Hallazgos: Arbol tráqueo bronquial principal permeable. Finas bronquiectasias cilíndricas en ambos lóbulos superiores a derecha, asociadas a escasas opacidades ramificadas. Disminución de volumen del segmento ápico posterior del lóbulo superior izquierdo, bula subpleural de 15 mm. a este nivel asociada a engrosamiento focalizado de la pleura y algunas calcificaciones. Placas pleurales calcificadas a izquierda. Nódulo pulmonar densamente calcificado en segmento basal posterior de lóbulo inferior derecho y basal lateral de lóbulo inferior izquierdo y segmento ápico posterior del lóbulo superior izquierdo. No observo derrame pleural. Hernia diafragmática postero-lateral con contenido adiposo bilateral. Aorta y arteria pulmonar de calibre normal. No hay adenopatías mediastínicas. Corazón de tamaño normal.
Impresión: Placas pleurales calcificadas a izquierda, pueden estar en el contexto de secuela de TBC pleural. Disminución de volumen y retracción en segmento ápico posterior a izquierda, posiblemente en este mismo contexto de secuelas TBC. Pequeñas opacidades ramificadas en lóbulos superiores asociadas a algunas bronquiectasias cilíndricas, que puedan representar fenómenos de impactación mucosa o diseminación broncógena infecciosa. No observo derrame pleural.